Tomografía computada de tórax

Descripción de hallazgos:
Se obtiene adecuada opacificación de la arteria pulmonar y sus ramas. Tronco de arteria pulmonar de calibre normal (2.9 cm). No se observan imágenes endoluminales sugerentes de trombos. Arbol traquebronquial principal permeable. Corazón de tamaño normal. No se observa derrame pericárdico. Pulmones bien insuflados. No se observan focos de condensación. Múltiples adenopatías mediastínicas y en regiones axilares. Calcificaciones parietales aórticas.

Impresión diagnóstica:
Examen negativo para tromboembolismo pulmonar. Múltiples adenopatías mediastínicas y axilares bilaterales, compatible con diagnóstico de referencia.